HALLAZGOS:
Vía aérea principal permeable, con algunas secreciones en el lumen de la traquea y bronquios fuentes. Pequeñas bronquiectasias en el lóbulo inferior derecho. No se observan focos de condensación. Tenues opacidades reticulares y algunas bronquiectasias por tracción en el lóbulo medio, de aspecto residual, sin cambios. Quistes enfisematosos bilaterales sin cambios. No se observa derrame pleural. Grandes vasos mediastínicos de calibre y trayecto conservados. Corazón de tamaño normal. Calcificaciones en arterias coronarias. Linfonodos mediastínicos de tamaño normal. Catéter reservorio en pared torácica anterior izquierda con extremo en vena innominada.

IMPRESIÓN:
Examen sin variaciones significativas respecto a estudio previo.